Informe de TC de tórax
Hallazgos: Se observa derrame pleural bilateral de moderada cuantía a derecha y laminar a izquierda. Fenómenos de atelectasia pasiva en el parénquima pulmonar adyacente al derrame pleural del lóbulo inferior derecho. Pequeño foco de relleno alveolar no mayor de 2 cm. de diámetro en el segmento basal posterior del lóbulo inferior derecho. Pequeños nódulos calcificados de aspecto benigno en el lóbulo inferior izquierdo y lóbulo superior derecho Nódulo de 5 mm. de diámetro en el segmento posterior del lóbulo superior derecho. Arbol tráqueo bronquial principal permeable. Placas cálcicas en las paredes aórticas.
Impresión diagnóstica: La imagen de relleno alveolar focal del lóbulo inferior derecho puede corresponder a un foco neumónico inicial. Derrame pleural bilateral. Nódulos pulmonares calcificados de aspecto benigno. Nódulo de naturaleza indeterminada en el segmento posterior del lóbulo superior derecho.